Informe de TC de tórax

Hallazgos:
Examen técnicamente adecuado, con buena opacificación de la arteria pulmonar y sus ramas. No se observan defectos de llene en las ramas de la arteria pulmonar compatibles con trombos. Tronco de la arteria pulmonar de 32 mm de diámetro. Cámaras cardiacas de tamaño conservado, con relación VD/VI < 1. Calcificación del anillo valvular aórtico y arterias coronarias. Pericardio sin alteraciones. Grandes vasos mediastínicos de trayecto normal. Ateromatosis calcificada aórtica. Pequeño neumomediastino posterior. Linfonodo hiliar derecho de 10 mm, con algunas calcificaciones. No se observan otros linfonodos mediastínicos aumentados de tamaño. Mínimo neumotórax izquierdo. No se observa neumotórax derecho ni derrame pleural. Tráquea y bronquios principales permeables. Se aprecia imágenes de panal bilateral de predominio subpleural con un gradiente ápico basal asociado a bronquiectasias por tracción, de similar distribución que en estudio previo. No se identifica imagen de condensación ni nódulos sospechosos. Disminución de altura y acuñamiento anterior de los cuerpos vertebrales de T2, T8 y T9, sin cambios significativos. No se identifican lesiones óseas de aspecto agresivo.

Impresión diagnóstica:
Examen sin evidencia de tromboembolismo pulmonar. Mínimo neumotórax izquierdo. Pequeño neumomediastino. Enfermedad pulmonar intersticial con patrón compatible con UIP. Aumento de calibre de la arteria pulmonar. Ateromatosis aórtica y coronaria.